Descripción de hallazgos: Árbol traqueo-bronquial principal permeable. Pulmones sin imágenes de condensación. Han regresado casi totalmente las tenues opacidades en vidrio esmerilado peribroncovasculares y los nódulos centrolobulillares mal definidos bilaterales descritos en tomografía previa. Solo es visible una opacidad nodular en vidrio esmerilado mal definida de 7 mm en el segmento basal lateral del lóbulo inferior derecho (imagen 208), la que no presenta variaciones significativas. No han aparecido imágenes de condensación. Nódulo pulmonar sólido lingular de 5 mm (imagen 172), sin cambios. No han aparecido otros nódulos. Superficie pericárdica sin alteraciones. No ha aparecido derrame pleural. Corazón de tamaño normal. Grandes vasos mediastínicos de trayecto y calibre normales. Placas de ateroma calcificadas aortocoronarias. No se observa adenopatías mediastínicas ni hiliares. Esqueleto torácico sin lesiones destructivas ni infiltrativas evidentes.
Impresión: Regresión de las opacidades en vidrio esmerilado bilaterales, con persistencia de una pequeña opacidad nodular basal derecha. Nódulo pulmonar lingular indeterminado, sin cambios. Ateromatosis aortocoronaria.